TC de tórax

Descripción de hallazgos:
Árbol traqueo-bronquial principal permeable. Han aparecido múltiples pequeños nódulos pulmonares poco definidos, algunos cavitados, no mayores de 5 mm, de predominio en lóbulos superiores, asociados a enfisema paraseptal leve y trazas de enfisema centroacinar. Pequeño nódulo de 2 mm en el segmento basal anteromedial del lóbulo inferior izquierdo (imagen 195), sin cambios. No se observa nódulos de morfología sospechosa. No se observa derrame pleural ni pericárdico. Corazón de tamaño normal. Grandes vasos mediastínicos de calibre y trayecto normales. No se identifica linfonodos mediastínicos aumentado de tamaño. Esqueleto torácico sin lesiones traumáticas ni destructivas

Impresión diagnóstica:
Hallazgos compatibles con Histiocitosis de células de Langerhans. Enfisema pulmonar leve. Sin evidencias de diseminación secundaria.